TC de tórax
Hallazgos: Ausencia de parénquima pulmonar derecho, con presencia de numerosas bronquiectasias quísticas, ascenso del hemidiafragma derecho e hiperinsuflación compensatoria pulmonar izquierda. Desviación de las estructuras mediastínicas a derecha. Tráquea y bronquio fuente izquierdo de calibre normal, permeables. Bronquio fuente derecho presente. Foco de condensación en segmento superior del lóbulo inferior izquierdo y numerosos pequeñas opacidades nodulares mal definidas en segmentos basales del lóbulo inferior izquierdo. Asocia engrosamiento difuso de las paredes bronquiales e imágenes de impactación mucosa de la vía aérea distal, predominantemente en lóbulo inferior izquierdo. También se observan bronquiectasias en los segmentos ápico posterior del lóbulo superior izquierdo y en el segmento superior del lóbulo inferior izquierdo. No se observa derrame pleural ni pericárdico. Corazón de tamaño normal, desplazado completamente a derecha. Tronco de la arteria pulmonar y ramas principales derecha e izquierda de calibre conservado. Ramas segmentarias de la arteria pulmonar izquierda no visualizadas. Aorta y vasos supraaórticos de calibre normal. Irregularidad cortical en 6ª y 7º arco costal derecho. Fusión costal y puente óseo ¿constitucional? ¿Secuelar traumático? Esqueleto torácico sin lesiones óseas infiltrativas evidentes. En cortes visibles del abdomen se observa un pequeño cálculo de 4 mm en el riñón derecho.
Impresión: Ausencia de parénquima pulmonar derecho con bronquiectasias quísticas ipsilaterales e hiperinsuflación compensatoria pulmonar izquierda. Correlacionar con antecedentes médico-quirúrgicos. Foco de condensación y signos de bronquiolitis infecciosa en el lóbulo inferior izquierdo. Bronquiectasias del pulmón izquierdo. Nefrolitiasis derecha.